Informe de TC de tórax

Hallazgos:
Examen técnicamente adecuado, con buena opacificación de la arteria pulmonar y sus ramas. Moderado artefacto de movimiento respiratorio. No se identifican defectos de llene sugerentes de trombos. Tronco de la arteria pulmonar mide 27 mm de diámetro. Corazón de tamaño normal. Aorta de calibre normal. Vena cava superior permeable. Aneurisma del septo interauricular, incurvado a izquierda. Árbol tráqueo-bronquial principal permeable. Tubo endotraqueal bien posicionada, a 3 cm de la carina. Extenso foco de condensación del lóbulo inferior izquierdo. Múltiples focos en vidrio esmerilado bilaterales con predominio en ambos lóbulos superiores. No se observa derrame pleural ni neumotórax. Linfonodos mediastínicos de tamaño normal. Sonda enteral con extremo distal en tercio inferior del esófago. Tiroides parénquima heterogéneo. Hepatomegalia y esteatosis hepática.

Impresión diagnóstica:
Examen sin evidencia de tromboembolismo pulmonar actual. Condensación lobal inferior izquierda, múltiples focos de condensación parcial bilaterales. Aneurisma del septo interauricular, incurvado a izquierda.